Tomografía computada de tórax

Hallazgos:
Árbol tráqueo-bronquial principal permeable. Grandes vasos mediastínicos de trayecto y calibre normal. Pulmones bien insuflados, sin imágenes de condensación. Finas bandas atelectásicas bibasales. Nódulo de 5mm, bien delimitado, en el segmento anterior del lóbulo superior derecho. Nódulo de 3mm en segmento basal medial del lóbulo inferior derecho. Pequeño foco de condensación periférico en el segmento basal anterior del lóbulo inferior derecho. No se observa derrame pleural. No se observa linfonodos mediastínicos aumentados de tamaño. Corazón de tamaño normal.

Impresión:
Nódulos derechos de naturaleza indeterminada. Pequeño foco de condensación periférico del LID.